HALLAZGOS: Árbol tráqueo-bronquial principal permeable. Grandes vasos mediastínicos de trayecto y calibre normal. Pequeñas calcificaciones parietales a nivel del arco aórtico y aorta descendente. Nódulo tiroideo derecho heterogéneo, con pequeñas calcificaciones en su espesor y que mide 20 mm de diámetro mayor. Pulmones sin imágenes de condensación ni nódulos mayores a 4 mm. Leve enfisema paraseptal en relación a los lóbulos superiores. No se observa derrame pleural. No se observa linfonodos mediastínicos aumentados de tamaño. Corazón de tamaño normal. Esqueleto sin lesiones. Incidentalmente se observa aumento del tamaño renal derecho, asociada a moderada hidroureteronefrosis secundaria a dos cálculos impactados en el tercio medio del uréter a nivel del cruce con los vasos iliacos y que miden 17 y 11 mm en sus diámetro mayores y presentan una densidad de 1400 y 1020 UH respectivamente. Quiste de aspecto simple renal izquierdo, que mide 5 mm. Próstata aumentada de tamaño, impronta el piso vesical y mide 52 mm de diámetro transverso.
IMPRESIÓN: Leve enfisema paraseptal apical bilateral. Nodulo tiroideo derecho. Se sugiere evaluar con ecografia. Moderada hidrourteronefrosis derecha, secundaria cálculos impactados a nivel del cruce del uréter con los vasos iliacos. Quiste renal izquierdo, Bosniak I. Aumento del tamaño prostático.